Hallazgos: Árbol tráqueo-bronquial principal permeable. Secreciones en tráquea y bronquios principales, y un tapón mucoso en el bronquio para lóbulo inferior izquierdo, no presentes en estudio previo. Divertículo traqueal superior posterolateral derecho, sin cambios. Ha aparecido un foco de condensación en los segmentos basales medial posterior y lateral del lóbulo inferior derecho, asociado a pequeños focos de condensación y nódulos en vidrio esmerilado en ambas bases, língula y lóbulo medio, de predominio peribroncovascular. No se observan nódulos sospechosos. Mínimo derrame pleural derecho. No se observa derrame pleural a izquierda ni neumotórax. Corazón de tamaño normal. Grandes vasos mediastínicos de trayecto y calibre normal. Leve ateromatosis aórtica. No se observa linfonodos mediastínicos aumentados de tamaño. Esqueleto torácico sin lesiones traumáticas ni destructivas.
Impresión diagnóstica: Signos de neumonía multifocal, de predominio basal derecha. Considerar etiología aspirativa. Resto sin modificaciones significativas.